Informe de TC de tórax

Hallazgos:
Tráquea permeable. Leve engrosamiento de las paredes bronquiales. Disminución de calibre e irregularidad de los bronquios para el lóbulo superior derecho y lóbulo medio, con disminución de volumen completo del parénquima distal del lóbulo medio y parcial del lóbulo superior. No se observan imágenes de condensación ni nódulos sospechosos. Leve a moderado enfisema centrolobulillar y paraseptal bilateral. Corazón de tamaño normal. Pericardio sin alteraciones. Grandes vasos mediastínicos de trayecto y calibre normal. Placas ateromatosas calcificadas aorto-coronarias y de vasos supraaórticos. No se observa derrame pleural. Hernia hiatal conteniendo fondo gástrico. Secuelas de fracturas costales derechas. Nódulo con densidad de partes blandas de 17 mm en glándula suprarrenal derecha de naturaleza indeterminada en este estudio sin medio de contraste. Nódulo calcificado en la periferia de 7 mm ubicado en el riñón izquierdo.

Impresión:
Atelectasia completa del lóbulo medio y parcial del lóbulo superior derecho, posiblemente residual. Enfisema pulmonar. Ateromatosis aorto-coronaria. Hernia hiatal. Nódulo suprarrenal derecho de naturaleza indeterminada.